Informe de TC de tórax

Hallazgos:
Examen técnicamente limitado por artefacto de movimiento respiratorio. Examen técnicamente adecuado, con buena opacificación de la arteria pulmonar y sus ramas. No se observan defectos de llene en el árbol arterial pulmonar compatibles con trombos. Tronco de la arteria pulmonar de 32 mm de diámetro. Cámaras cardiacas de tamaño conservado, con relación VD/VI < 1. Grandes vasos mediastínicos sin alteraciones. No se observan linfonodos mediastínicos aumentados de tamaño. No se observa derrame pleural ni pericárdico. Árbol traqueo-bronquial principal permeable. Pulmones adecuadamente insuflados, sin imágenes de condensación ni nódulos mayores a 6 mm. No se observan rasgos de fractura en los segmentos costales visualizados.

Impresión diagnóstica:
Examen negativo para TEP. Atelectasias basales subsegmentarias bilaterales. Dilatación del tronco de la arteria pulmonar.